HALLAZGOS:
Árbol traqueo-bronquial principal permeable. Derrame pleural bilateral de leve cuantía. Focos de condensación y atelectasia parcial de los lóbulos inferiores. Bandas atelectásicas subsegmentarias en el aspecto posterior de los lóbulos superiores y língula. Imagen quística de 7 mm en segmento posterior del lóbulo superior derecho, inespecífica. Corazón de tamaño normal. Pericardio sin alteraciones. Grandes vasos mediastínicos de trayecto y calibre normales. Catéter yugular derecho con extremo distal insinuado en vena cava superior. Imágenes densas lineales que siguen el trayecto de ramas arteriales pulmonares segmentarias y subsegmentarias mediales del lóbulo medio y subsegmentarias anteriores del lóbulo superior izquierdo. Linfonodos mediastínicos de tamaño normal. Cambios post quirúrgicos y material de osteosíntesis en cuerpos vertebrales desde T10 a L2, con material cemento en el cuerpo vertebral de D9.

IMPRESIÓN:
Condensación y atelectasia bibasal. Derrame pleural bilateral leve. Imágenes densas en ramas arteriales pulmonares segmentarias y subsegmentarias bilaterales, que pudieran corresponder a material de osteosíntesis embolizado. Cambios post quirúrgicos de columna dorsal inferior y lumbar.